Hallazgos:
Árbol tráqueo-bronquial principal permeable. Grandes vasos mediastínicos de trayecto y calibre normal. Pulmones bien insuflados, sin imágenes de condensación. Focos de aumento de densidad en vidrio esmerilado en las regiones inferiores de ambos pulmones que le dan un patrón de atenuación en mosaico, sin embargo las zonas de menor densidad presentan calibre normal de la vascularización. Nódulos calcificados bilaterales, el mayor de 5 mm en segmento lingular inferior de LSI. El nódulo visible en radiografía también corresponde a un granuloma. No se observa derrame pleural. No se observa linfonodos mediastínicos aumentados de tamaño. Corazón de tamaño normal.

Impresión diagnóstica:
Nódulos calcificados de aspecto benigno. Hallazgos sugerentes de enfermedad intersticial relacionada al consumo de tabaco (DIP).